HALLAZGOS: Persiste dilatación de la aorta ascendente, mide 37 mm del segmento descendente de 19 mm, sin cambios. Engrosamiento parietal concéntrico que se extiende desde la raíz aórtica hasta la aorta abdominal, con compromiso de los vasos supraaórticos, de predominio en arteria carótida común izquierda, asociado a cambios de aspecto inflamatorio del tejido adiposo periaórtico, sin cambios significativos. El engrosamiento parietal se extiende al origen de la arteria CD. La arteria vertebral derecha es filiforme. Dilatación de arterias bronquiales derechas, hasta 4 mm, sin cambios. El tronco de la arteria pulmonar mide 28 mm. Asimetría de las arterias pulmonares principales, con menor tamaño de la rama derecha. Estenosis filiforme de la arteria segmentaria del lóbulo inferior derecho, sin variación. Árbol traqueo-bronquial principal permeable. Densidades lineales y engrosamiento septal liso y asociado a tenue vidrio esmerilado en el lóbulo inferior derecho. No se observa condensaciones ni nódulos pulmonares. No se observa linfonodos mediastínicos aumentados de tamaño. Corazón de tamaño normal. No se observa derrame pleural ni pericárdico. Esqueleto torácico sin lesiones infiltrativas.
IMPRESIÓN: Control de arteritis de Takayasu, con compromiso aórtico, de troncos supraórticos y de ramas arteriales pulmonares derechas, estable respecto a estudio previo. Signos congestivos del lóbulo inferior derecho.